TOMOGRAFÍA COMPUTADA DE TÓRAX
DESCRIPCIÓN DE HALLAZGOS: Contraste adecuado de la arteria pulmonar y sus ramas, no se observaron defectos de llenado que sugieran trombos. Corazón de tamaño normal. No se observa derrame pericárdico. El tronco de la arteria pulmonar de calibre normal, mide 24 mm. Aorta torácica permeable y de calibre normal. No se observaron adenopatías. Leve derrame pleural izquierdo. Reservorio de quimioterapia en región pectoral derecha, con extremo de catéter en la unión cavo atrial superior. Vía aérea principal permeable. No se observa focos de condensación ni nódulos pulmonares. Atelectasias subsegmentarias en los lóbulos inferiores, mayor a izquierda. Sin lesiones óseas de carácter agresivo.
IMPRESIÓN: Sin evidencias de tromboembolismo pulmonar. Leve derrame pleural izquierdo.